Hallazgos:
Examen técnicamente limitado por artefactos de movimiento respiratorio. Buena opacificación de la arteria pulmonar.No se observan defectos de llene la arteria pulmonar y sus ramas principales, compatibles con trombos. Tronco de la arteria pulmonar de 32 mm de diámetro. Aumento de tamaño de las cámaras cardiacas izquierdas. El ventrículo izquierdo mide hasta 60 mm de diámetro. VD/VI menor 1. Pericardio sin alteraciones. Grandes vasos mediastínicos de disposición normal.. No se observan linfonodos mediastínicos mayores de 10 mm de diámetro menor. Leve cantidad de derrame pleural bilateral, mayor a derecha. Árbol traqueo-bronquial principal permeable. Atelectasias parciales de ambos lóbulos inferiores. Múltiples focos parcheados de condensación y en vidrio esmerilado, peribroncovasculares bilaterales, de predominio hacia ambas bases. Aumento de grosor del insterticio interlobulillar hacia ambas bases. No se observan nódulos sospechosos.

Impresión:
Examen sin evidencias de tromboembolismo pulmonar. Los hallazgos descritos en el parénquima pulmonar son inespecíficos, en los diagnósticos diferenciales considerar compromiso inflamatorio-infeccioso, congestión pulmonar, hemorragia alveolar. Aumento de tamaño de las cámaras cardiacas izquierdas. Derrame pleural bilateral. Atelectasia parcial de ambos lóbulos inferiores.